Hallazgos:
Examen técnicamente adecuado, con buena opacificación de la arteria pulmonar y sus ramas. No se observan defectos de llene en el árbol arterial pulmonar compatibles con trombos. Tronco de la arteria pulmonar de 24 mm de diámetro. Cámaras cardiacas de tamaño conservado, con relación VD/VI < 1. Grandes vasos mediastínicos sin alteraciones. Placas ateromatosas calcificadas en el cayado aórtico y vasos supraaórticos. No se observan linfonodos mediastínicos aumentados de tamaño. Adenopatía hiliar derecha de 14 mm en el eje corto. Superficies pleurales y pericardio sin alteraciones. Árbol traqueo-bronquial principal permeable. Enfisema centrilobulillar Se observan múltiples focos de relleno alveolar mal definidos, distribuidos en ambos campos pulmonares, asociado a leve distorsión de la arquitectura parenquimatosa en la región periférica del segmento apical de lóbulo superior derecho. Esqueleto torácico sin lesiones traumáticas. Foco de enostosis en el cuerpo vertebral T11.

Impresión diagnóstica:
Examen sin evidencias de tromboembolismo pulmonar. Enfisema centrillobulillar Los hallazgos descritos a nivel pulmonar pueden estar un contexto inflamatorio-infeccioso en evolución Ateromatosis cálcica de aorta y vasos supraaórticos.